Hallazgos:
Tráquea y bronquios permeables. Pequeño tráqueocele. Leve engrosamiento bronquial bilateral. Leve enfisema pulmonar paraseptal con bulas apicales de hasta 15 mm. No se observan focos de condensación. Nódulo de 7 mm en el lóbulo superior derecho, adyacente a la cisura menor (imagen 156) y nódulo de 3 mm en el lóbulo medio (imagen 193). No se observa derrame o engrosamiento pleural. Arteria pulmonar de calibre conservado. Aorta torácica de trayecto y calibre normal. No se observan adenopatías hiliares o mediastínicas. Linfonodos cervicales inferiores y axilares normales. Estructura ósea sin lesiones destructivas o infiltrativas.

Impresión diagnóstica:
Nódulos pulmonares derechos inespecíficos. Enfisema pulmonar.